Informe de TC de tórax
Descripción de hallazgos: Árbol traqueo bronquial principal permeable. No se observa focos de condensación. Los nódulos descritos en el lóbulo superior derecho (imágenes 113 y 151) y en el lóbulo medio (imagen 163) se encuentran estables en tamaño. El nódulo poligonal con aspecto de linfonodo pulmonar (imagen 189), sin cambios. Opacidades reticulares bibasales periféricas, sin cambios. Superficie pleural sin alteraciones. Corazón de tamaño normal. No se observa derrame pericárdico. Grandes vasos mediastínicos de calibre y trayecto normales. Placas de ateroma calcificadas marginales en el arco aórtico. Linfonodos mediastínicos de tamaño normal. Esqueleto torácico sin lesiones traumáticas ni infiltrativas evidentes.
Impresión diagnóstica: Nódulos pulmonares estables. Leve reticulado pulmonar bibasal sin cambios. Ateromatosis aórtica.